Informe de TC de tórax
Hallazgos: Examen técnicamente adecuado, con buena opacificación de la arteria pulmonar y sus ramas. No se observa defectos de llene en el árbol arterial pulmonar compatibles con trombos. Tronco de la arteria pulmonar de 24 mm de diámetro. Cámaras cardiacas de tamaño conservado, con relación VD/VI < 1. Pericardio sin alteraciones. Restantes vasos mediastínicos sin alteraciones. Catéter venoso central yugular derecho con extremo distal en vena cava superior. No se observa linfonodos mediastínicos aumentados de tamaño. Leve derrame pleural bilateral. Árbol traqueo-bronquial principal permeable. Pulmones sin imágenes de condensación ni nódulos. Atelectasias parciales de los segmentos basales posteriores de forma bilateral y atelectasias subsegmentarias de los segmentos laterales de los lóbulos inferiores. Esqueleto torácico sin lesiones traumáticas ni infiltrativas. Dos focos escleróticos inespecíficos en la cabeza humeral derecha.
Impresión: Examen sin evidencias de tromboembolismo pulmonar. Leve derrame pleural bilateral.